Tomografía computada de tórax
Hallazgos: Árbol tráqueo-bronquial principal permeable. Grandes vasos mediastínicos de trayecto y calibre normal. Pulmones bien insuflados. Atelectasia pulmonar basal postero-lateral izquierda y otras subsegmentarias bibasales, asociado a leve derrame pleural izquierdo. No se observa linfonodos mediastínicos aumentados de tamaño. Corazón de tamaño normal.
Impresión diagnóstica: Atelectasia pulmonar basal izquierda asociada a leve derrame pleural ipsilateral.